TC de tórax
Descripción de hallazgos: Vía aérea principal permeable. Tubo traqueal con extremo distal a 22 mm de la carina. Han aparecido extensas opacidades de relleno alveolar y en vidrio esmerilado perihiliares bilaterales. No se observa engrosamiento septal. Moderado derrame pleural bilateral, mayor a derecha y mayor que en examen previo, con densidad de agua y sin signos de organización. No se observa neumotórax. Grandes vasos mediastínicos de calibre conservado. Corazón de tamaño normal, no se observa derrame pericárdico. Linfonodos mediastínicos de tamaño normal. Catéter subclavio derecho con extremo distal en vena cava superior. Sonda enteral avanzada a abdomen. Han disminuido los cambios inflamatorios y el hematoma de partes blandas de la región subclavia izquierda. Signos de daño hepático crónico asociado a hipertensión portal, conocidos, con leve aumento de la ascitis. Disminución de altura y esclerosis de la plataforma superior de los cuerpos vertebrales dorsales inferiores, descritas en examen anterior.
Impresión: Compromiso alveolar multifocal bilateral, que puede corresponder a hemorragia alveolar o ser de origen inflamatorio - infeccioso. Moderado derrame pleural bilateral.